TC de tórax
Hallazgos: Árbol tráqueo bronquial permeable. Artefacto de movimiento que limitan parcialmente la evaluación. Pulmones levemente hipoinsuflados. No se observan imágenes de condensación ni nódulos sospechosos. Superficies pleurales y pericárdicas sin alteraciones. Aorta torácica y arteria pulmonar de calibre y trayecto normal. Corazón de tamaño normal. No se observan linfonodos mediastínicos mayores de 10 mm. Esqueleto óseo sin lesiones destructivas ni infiltrativas.
Impresión: Examen sin hallazgos sugerentes de diseminación en el tórax